Hallazgos:
Examen técnicamente adecuado, con buena opacificación de la arteria pulmonar y sus ramas. Tronco de la arteria pulmonar de 25 mm de diámetro. No se identifican defectos de llene en arterias pulmonares compatibles con trombo. Corazón de tamaño normal. Aorta de calibre normal. Vena cava superior permeable. Árbol tráqueo-bronquial principal permeable. No se identifican condensaciones. Superficies pleurales y pericardio sin alteraciones. No se observa derrame pleural ni neumotorax. Linfonodos mediastínicos de tamaño normal.

Impresión diagnóstica:
Examen sin evidencia de tromboembolismo pulmonar actual.